TC de tórax

Hallazgos:
Árbol tráqueo-bronquial principal permeable. Nódulo de 4 mm en segmento apical de lóbulo superior derecho. Nódulos subpleurales de 2 y 4 mm en segmentos apicoposterior del lóbulo superior y basal lateral del lóbulo inferior a izquierda. No se observa derrame pleural. No se observa linfonodos mediastínicos aumentados de tamaño. Grandes vasos mediastínicos de calibre conservado, con placas de ateromas calcificadas parietales aórticas y en troncos supraaórticos, de superficie irregular en arco y aorta descendente. Corazón de tamaño normal.

Impresión:
Pequeños nódulos pulmonares bilatarales sin cambios significativos. Ateromatosis cálcica aórtica y de troncos supraaórticos, con placas de aspecto vulnerable aórticas.